Tomografía computada de tórax
Descripción de hallazgos: Aorta elongada. Se identifica leve dilatación de su porción ascendente de hasta 42 mm, y del arco aórtico de hasta 39 mm, no identificando flaps de disección, aneurismas ni trombos. Artefacto de flujo en el arco aórtico y aorta descendente. Leve ateromatosis del arco aórtico y del origen de los troncos supraaórticos, los que se encuentra levemente elongados. Calcificaciones coronarias y en el anillo valvular aórtico. Examen con regular opacificación de la arteria pulmonar y sus ramas, en estas condiciones no se observa categóricos defectos de llene en el árbol arterial pulmonar principal que sugieran trombos. Tronco de la arteria pulmonar de calibre normal, mide 27 mm de diámetro. Cámaras cardiacas de tamaño conservado, con relación VD/VI < 1. Adenopatías paratraqueal inferior derecha y subcarinal de hasta 10 mm. No se observa otros linfonodos mediastínicos ni hiliares pulmonares aumentados de tamaño. Superficies pleurales y pericárdica sin alteraciones. Leve cantidad de líquido en saco pericárdico. Árbol traqueo-bronquial principal permeable, con leve engrosamiento difuso de las paredes bronquiales. Pulmones sin imágenes de condensación. Pequeña imagen nodular de contornos irregulares en el segmento apicoposterior del lóbulo superior izquierdo de 4 mm. No se identifican otros nódulos pulmonares. Mínimo enfisema paraseptal. Esqueleto torácico sin lesiones destructivas infiltrativas evidentes. Puentes óseos intervertebrales y calcificación del ligamento longitudinal común anterior de los segmentos cervicales bajos y dorsales. Aumento de volumen tiroideo a expensas del lóbulo derecho, en el que se identifica un nódulo de hasta 32 mm. Pequeñas imágenes quísticas hepáticas. Clips quirúrgicos en el lecho vesicular. Quistes simples renales corticales y parapiélicos derechos.
Impresión diagnóstica: Examen sin evidencias de disección aórtica ni tromboembolismo pulmonar de ramas principales. Leve dilatación de la aorta ascendente y el arco aórtico. Ateromatosis aortocoronaria y de troncos supraaórticos. Calcificaciones del anillo valvular aórtico. Adenopatías mediastínicas, inespecíficas. Leve derrame pericárdico. Mínimo enfisema pulmonar Pequeño nódulo pulmonar apical izquierdo, indeterminado y que se sugiere controlar. Signos de hiperostosis esquelética idiopática difusa. Bocio nodular, que se sugiere valorar dirigidamente con ecografía. Quistes hepáticos y renales derechos.